TC de tórax

Hallazgos:
Sospecha de neoplasia oculta, Obs síndrome paraneoplásico, Poliartralgias en estudio. Hallazgos. Examen limitado por adquisición en espiración y artefacto de movimiento respiratorio, que disminuye la calidad de imagen. Vía aérea principal permeable. Engrosamiento difuso de las paredes bronquiales. No se observa focos de condensación ni nódulos de carácter sospechoso, tampoco derrame pleural. Grandes vasos mediastínicos permeables y de calibre conservado. Pequeñas calcificaciones parietales en la aorta descendente. Corazón de tamaño normal, no se observa derrame pericárdico. Pequeñas calcificaciones en el anillo mitral y en arterias coronarias. Aumento de tamaño de la glándula tiroides. No se observaron adenopatías por criterio de tamaño. Ginecomastia bilateral. No se observa lesiones óseas de carácter agresivo. Secuelas de fracturas costales anteriores derechas.

Impresión:
Ateromatosis aortocoronaria. Bocio difuso.